Tomografía computada de tórax

Descripción de hallazgos:
Árbol tráqueo-bronquial principal permeable. Atelectasias subsegmentarias en ambas bases pulmonares. El foco de relleno alvelolar del segmento basal lateral del lóbulo inferior izquierdo no muestra cambios significativos. No se identifican nódulos pulmonares mayores a 4 mm. Neumotórax de escasa cuantía en el hemitórax izquierdo. No se observa derrame pleural. Corazón de tamaño normal. Grandes vasos mediastínicos de trayecto y calibres normales. Persisten las adenopatías paratraqueales subaórticas, subcarinales y de los hilios pulmonares, las que miden hasta 2 cm.

Impresión:
Neumotórax izquierdo de leve cuantía. Foco de relleno alveolar del lóbulo inferior izquierdo sin cambios significativos. Persistencia de adenopatías mediastínicas e hiliares bilaterales. Atelectasias subsegmentarias bibasales que limitan la evaluación pulmonar a este nivel.